Tomografía computada de tórax

Hallazgos:
Vía aérea principal permeable. Tubo traqueal a 14 mm de la carina. Atelectasia parcial de los lóbulos inferiores. Nódulo subsólido del segmento anterior del lóbulo superior izquierdo de 10 mm. Derrame pleural laminar izquierdo. Aumento de calibre del tronco arterial pulmonar hasta 31 mm. Placas de ateroma parcialmente calcificadas aórticas y en troncos supraaórticos. Corazón de tamaño conservado. Leve derrame pericárdico. Nódulo bien delimitado con realce heterogéneo en el mediastino anterior de 25 x 18 mm. No se observa adenopatías mediastínicas, hiliares ni axilares. Tiroides aumentada de tamaño en forma difusa. Catéter central derecho con extremo distal en vena cava superior. Sonda enteral avanzada a abdomen. Esqueleto torácico sin lesiones destructivas.

Impresión:
Atelectasias bibasales. Nódulo subsólido pulmonar del lóbulo superior izquierdo. Se sugiere controlar en 3 meses. Nódulo mediastínico anterior que puede corresponder a timoma. Tubo traqueal en posición baja. Ateromatosis aórtica. Leve dilatación del tronco pulmonar. Leve derrame pericárdico. Bocio.